Hallazgos:
Corazón de tamaño normal. Dilatación de la aorta ascendente, alcanzando un diámetro de 41 mm. Calcificación moderada de la aorta descendente. Calcificación de vasos coronarios. No se demostró derrames pleural, ni pericárdico. Tráquea y grandes bronquios permeables de calibre conservado, múltiples nódulos pulmonares bilaterales compatibles con implantes, a modo de ejemplo un nódulo en lóbulo inferior izquierdo de 10 mm, y un nódulo en el lóbulo medio de aproximadamente 7 mm., similar a lo descrito en estudio previo. Superficies pleurales, pericardio sin alteraciones. Reservorio subcutáneo en pared torácica superior derecha, extremo distal del catéter dirigido hacia cefálico por la vena yugular interna derecha.

Impresión diagnóstica:
Neoplasia diseminada, múltiples implantes pulmonares bilaterales. Dilatación de aorta ascendente. Ateromatosis aórtica y coronaria.